Tomografía computada de tórax
Descripción de hallazgos: Aorta torácica de trayecto conservado, con escasas placas ateromatosas calcificadas parietales. No se observa flap de disección ni hematoma parietal. Medidas de la aorta torácica: - Prótesis valvular biológica aórtica: 21 mm. - Aorta ascendente proximal: 39 x 40 mm. - Aorta ascendente distal: 29 x 30 mm. - Arco aórtico distal: 25 x 25 mm. - Istmo: 21 x 23 mm. - Aorta descendente: 23 x 24 mm. - Aorta a nivel del diafragma: 23 x 23 mm. Troncos supraaórticos permeables y de calibre normal, con una pequeña placa ateromatosa calcificada en el tronco braquiocefálico. Tronco de la arteria pulmonar de calibre normal, mide 18 mm de diámetro. No se identifican trombos en sus ramas principales. Corazón de tamaño normal, sin derrame pericárdico. Calcificaciones coronarias. Prótesis valvular aórtica de aspecto conservado. Linfonodos mediastínicos, hiliares ni axilares de tamaño normal. Superficies pleurales sin alteraciones. Árbol traqueo-bronquial principal permeable. Pulmones adecuadamente insuflados, sin imágenes de condensación ni nódulos sospechosos. Leve enfisema pulmonar centrolobulillar Esqueleto torácico sin lesiones infiltrativas evidentes. Alambres de esternotomía alineados y continuos. Nódulo tiroideo derecho de 24 mm, de similar tamaño.
Impresión diagnóstica: Aneurisma de la aorta ascendente proximal, sin cambios significativos respecto a estudio previo. Enfermedad ateromatosa aórtica, de vasos supraaórticos y coronaria. Enfisema pulmonar leve. Nódulo tiroideo derecho.